TC de tórax
Hallazgos: Tráquea y bronquios principales permeables. Estrechamiento del bronquio lobar superior izquierdo y oclusión del bronquio lobar inferior izquierdo, probablemente debido a secreciones intraluminales o coagulo, lo que determina una atelectasia casi completa del lóbulo inferior de ese lado. Bronquios derechos permeables. Grandes vasos mediastínicos de trayecto y calibre normal. Múltiples opacidades focales bilaterales, algunas más nodulares, que tienden tener localización peribronquial y peribronquiolar; las cuales ya se veían en TC previa. No se observa derrame pleural. No se observa linfonodos mediastínicos aumentados de tamaño. Linfonodo calcificado a izquierda. Corazón de tamaño normal.
Impresión: Opacidades multifocales peribronquiales. El componente nodular es más sugerente de Wegener dentro de las vasculitis pulmonares. Atelectasia del lóbulo inferior izquierdo por oclusión del bronquio lobar.